INFORME DE TC DE TÓRAX
HALLAZGOS: Vía aérea principal permeable. Nódulo sólido del lóbulo medio de similar tamaño (imagen 124) mide 4 mm, al igual que el ubicado en el segmento posterior del lóbulo inferior izquierdo (imagen 247). No han aparecido nuevos nódulos. Persiste la banda atelectásica de la língula. Tenues opacidades parcheadas en vidrio esmerilado en los lóbulos inferiores, algo mayor a derecha. No se observa focos de condensación. Aorta torácica y arteria pulmonar de calibre conservado. Signos de trombosis venosa crónica yugular interna derecha. Adherido al catéter a nivel de la vena innominada se observa una pequeña imagen nodular hipodensa que protruye al lumen sugerente de trombo. Otra imagen similar parietal en la vena cava superior. Corazón de tamaño normal. No se observa adenopatías hiliares o mediastínicas. Estructura ósea sin lesiones. Reservorio de quimioterapia subcutáneo izquierdo con catéter ubicado en vena cava superior.
IMPRESIÓN: Pequeños nódulos pulmonares, sin cambios. Tenues focos de vidrio esmerilado en lóbulos inferiores, inespecífico. Signos de trombosis venosa crónica yugular interna derecha y pequeños trombos no oclusivos asociados a catéter en vena innominada y vena cava superior.